Hallazgos: Arteria pulmonar de calibre normal a nivel de su tronco principal. No se identifican imágenes de trombo Vasos mediastínicos de configuración habitual. No se observa linfonodos mediastinicos aumentados de tamaño. Arbol traqueobronquial principal permeable. Areas de atenuación en vidrio esmerilado en el segmento apical y anterior del lobulo superior derecho, que posiblemente corresponden a sangre . El lumen del bronquio del segmento apical del lobulo superior derecho y una rama subsegmentaria se observan parcialmente ocupados por una imagen lineal que posiblemente corresponde a un coágulo. Banda densa de aspecto cicatricial en el segmento apicoposterior del lobulo superior izquierdo, asociada a bronquiectasias por tracción. Discreta dilatación de arterias bronquiales. Algunos nódulos periféricos de hasta 4 mm de diámetro en el lobulo superior derecho. No hay evidencias de derrame pleural ni neumotórax. Corazón de tamaño normal. Calcificaciones parietales aórticas y en las arterias coronarias.
Impresión diagnóstica: Examen negativo para tromboembolismo pulmonar. Areas de atenuación en vidrio esmerilado en el lobulo superior derecho, compatible con sangre en el espacio alveolar, dado el antecedente de hemoptisis. Ocupación parcial del bronquio segmentario apical del lobulo superior derecho, posiblemente por coágulo. Pequeños nódulos pulmonares en el lóbulo superior del pulmón derecho, periféricos de aspecto indeterminado.